Informe de TC de tórax

Descripción de hallazgos:
Vía aérea principal permeable. No se observa focos de condensación. Opacidades reticulares y en vidrio esmerilado periféricas bilaterales, con mayor compromiso en las bases, asociadas a aisladas bronquiolectasias por tracción. No se observa panalización, tampoco nódulos de carácter sospechoso. Leve enfisema pulmonar paraseptal. No se observa derrame pleural. Dilatación de la aorta ascendente, mide 41 mm. El tronco de la arteria pulmonar mide 30 mm. Corazón de tamaño normal. No se observaron linfonodos mayores de 10 mm. Sin lesiones óseas de carácter agresivo. Cambios quirúrgicos de gastrectomía en manga.

Impresión diagnóstica:
Signos de enfermedad pulmonar intersticial con patrón indeterminado para neumonía intersticial usual. Leve enfisema pulmonar. Dilatación de aorta ascendente.